TC de tórax

Descripción de hallazgos:
Árbol traqueo-bronquial principal permeable, con escasas secreciones en la tráquea. No se observa focos de condensación. El nódulo en el segmento lateral del lóbulo medio (imagen 228), el segmento basal posterior del lóbulo inferior derecho (imagen 225) y el nódulo subpleural del segmento basal posterior del lóbulo inferior izquierdo (imagen 212) no han presentado variaciones. No han aparecido nuevos nódulos. Leve enfisema pulmonar paraseptal. Fino retículo subpleural bibasal de predominio derecha, sin variaciones significativas. Superficies pleurales y pericárdica sin alteraciones. Corazón de tamaño normal. Grandes vasos mediastínicos de calibre y trayecto normales, con placas de ateromas en el arco aórtico y en la arteria coronaria izquierda. Dilatación del cayado aórtico, similar al estudio previo. Linfonodos paratraqueales inferiores aumentados de tamaño hasta 12 mm, sin variaciones significativas. Esqueleto torácico sin lesiones traumáticas ni infiltrativas evidentes. Pequeño nódulo tiroideo hipodenso a izquierda.

Impresión:
Pequeño nódulos pulmonares bilaterales y linfonodos mediastínicos levemente aumentados de tamaño, sin variaciones. Dilatación del cayado aórtico. Signos de enfermedad pulmonar intersticial leve. Pequeño nódulo tiroideo izquierdo. Ateromatosis aortocoronaria.